Tomografía computada de tórax

Antecedentes clínicos:
Febril. Se compara con tomografía del 15 de octubre.

Descripción de hallazgos:
Vía aérea principal permeable, traqueostomía bien situada. Leve engrosamiento parietal difuso con realce con el medio de contraste de la tráquea proximal a la traqueostomía, de aspecto inflamatorio. Derrame pleural bilateral moderado, sin signos de complicación, mayor que en examen previo y mayor a izquierda. Atelectasia parcial de los lóbulos inferiores. No han aparecido focos de condensación. Se ha resuelto el trombo yugular izquierdo. Persiste defecto de llenado de rama segmentaria lingular. Restantes vasos mediastínicos y corazón sin cambios. No se observa derrame pericárdico. Catéter central periférico izquierdo con extremo distal en vena cava superior. No han aparecido adenopatías. Resto del examen sin nuevos hallazgos relevantes que consignar.